TC de tórax

Hallazgos:
Tráquea y bronquios principales permeables. Nódulos pulmonares sólidos bilaterales de distribución aleatoria, han aumentado de tamaño, a modo de ejemplo, el mayor de ellos mide 26 x 38 mm en LII peribroncovascular, antes media 21 x 31mm. Nódulo de 9 mm en segmento apicoposterior del LSI (Imagen 76), antes 3 mm. Nódulo de 14 mm en segmento basal lateral del LID (Imagen 220), antes 7mm. Nódulo de 12mm en segmento superior del LII (Imagen 172) antes 7mm. Enfisema centrolobulillar bilateral. No se observa condensación pulmonar. Superficie pleural sin alteraciones. Pericardio fino. Grandes vasos mediastínicos de calibre y trayecto normal. Corazón de tamaño normal. Calcificaciones coronarias. Persiste adenopatía paraesofágica a izquierda, mide aproximadamente 13 mm, sin cambios significativos. Hernia hiatal, con engrosamiento parietal del esófago distal y del estómago, conocido. No se observa lesiones óseas infiltrativas. Secuelas de fracturas costales derechas. Reservorio para quimioterapia subcutáneo con extremo distal en aurícula derecha.

Impresión diagnóstica:
Nódulos pulmonares bilaterales de aspecto metastásico, que han aumentado significativamente de tamaño. Resto sin variaciones significativas.